TC de tórax
Hallazgos: Árbol traqueo bronquial principal permeable. Grandes vasos mediastínicos de trayecto y calibre normal. Pulmones bien insuflados, sin sombras de condensación ni nódulos. No observo adenopatías mediastínicas. No se observa derrame pleural. Corazón de tamaño normal.
Impresión: Examen sin hallazgos patológicos.